Hallazgos: Árbol traqueo-bronquial principal permeable. Atelectasia cicatricial del lóbulo medio derecho. Opacidad mal delimitada con disminución de volumen en segmentos basales del lóbulo inferior izquierdo, de similares características a lo descrito en tomografía de abdomen y pelvis precedente, probablemente de origen inflamatorio. Foco de relleno alveolar bien delimitado del segmento apical del lóbulo superior derecho, seudonodular (imagen 58) que se sugiere controlar. Múltiples opacidades centrolobulillares en el lóbulo superior derecho, con aspecto de bronquiolitis. Algunos nódulos de menos de 4 mm, inespecíficos. (Imagen 59, 99, 103.) Superficies pleurales y pericardio sin alteraciones. Corazón de tamaño global conservado, leve aumento de tamaño de ambas aurículas. Grandes vasos mediastínicos de trayecto y calibre normales. No se observan linfonodos mediastínicos aumentados de tamaño. Esqueleto torácico sin lesiones traumáticas ni infiltrativas evidentes.
Impresión: A atelectasia cicatricial del lóbulo medio. Foco de relleno alveolar seudonodular del lóbulo superior derecho, se sugiere controlar. Foco de bronquiolitis y opacidad basal izquierda, aspecto inflamatorio - Infeccioso.